TC DE TÓRAX
HALLAZGOS: Árbol traqueo-bronquial principal permeable. No se observa imágenes de condensación. Nódulo sólido de 3 mm en el segmento basal posterior del lóbulo inferior derecho (imagen 225), sin cambios. No han aparecido otros nódulos. Superficies pleurales sin alteraciones. No se observa derrame pleural. Leve derrame pericárdico. Corazón de tamaño normal. Grandes vasos mediastínicos de trayecto y calibre conservados. No se observa linfonodos mediastínicos aumentados de tamaño. Hemangioma en el cuerpo vertebral de T7. No se observa lesiones óseas traumáticas ni infiltrativas.
IMPRESIÓN DIAGNÓSTICA: Pequeño nódulo pulmonar basal derecho, estable en tamaño. Leve derrame pericárdico.